Informe de TC de tórax

Antecedentes:
TBC secuelar. Neumonía de lenta resolución. Obs inmunosupresión.

Hallazgos:
Tráquea y bronquios principales de calibre normal. Engrosamiento difuso de las paredes bronquiales. Bandas parenquimatosas retractiles asociadas a bronquiectasias cilíndricas y quísticas los lóbulos superiores de carácter cicatricial y algunos tapones mucosos. Impactación mucosa distal en lóbulos inferiores. Áreas de enfisema centrolobulillar y paraseptal moderado de predominio en lóbulos superiores. Densidades centrolobulillares en vidrio esmerilado en la língula. No se observa focos de condensación. No se observa derrame pleural. Corazón de tamaño normal. Calcificaciones valvulares aórticas y en arterias coronarias. Arteria pulmonar de calibre normal. Aorta de calibre y trayecto normales, con placas de ateroma calcificadas en las paredes. Adenopatías hiliares bilaterales de hasta 10 mm a derecha. Adenopatía paraaórtica de 10mm. No se identifican lesiones óseas destructivas. Nódulo hipodenso de 27 mm en suprarrenal izquierda.

Impresión diagnóstica:
Cambios cicatriciales apicales pleuropulmonares. Signos inflamatorios bronquiales en la língula. Pequeñas adenopatías hiliares y mediastinica, de carácter inespecífico. Moderado enfisema pulmonar. Ateromatosis aortocoronaria. Nódulo suprarrenal izquierdo.